Informe de TC de tórax

Descripción de hallazgos:
Artefactos de movimiento y adquisición en espiración. Examen con buena opacificación de la arteria pulmonar y sus ramas. No se observan defectos de llene en el árbol arterial pulmonar compatibles con trombos. Tronco de la arteria pulmonar de 28 mm de diámetro. Cámaras cardiacas de tamaño conservado, con relación VD/VI < 1. Grandes vasos mediastínicos sin alteraciones. Ateromatosis aórtica y de arterias coronarias. Adenopatía paratraqueal superior derecha de 10 mm. Superficies pleurales y pericardio sin alteraciones. Árbol traqueo-bronquial principal permeable. Secreciones traqueales y bronquiales derechas. Bandas atelectásicas basales derechas subsegmentarias. Bandas parenquimatosas en la língula. Engrosamiento bronquial difuso y densidades micronodulares centrolobulillares en segmentos basales del LID y en menor medida en el segmento posterior del LSD. Opacidad nodular mal definida de 5 mm en el segmento posterior del LSD (imagen 102). Nódulo cisural de 5 mm en el segmento superior del LII, posiblemente un linfonodo intrapulmonar (imagen 148). No se observan nódulos sospechosos. Esqueleto torácico sin lesiones traumáticas ni infiltrativas evidentes. Sonda enteral con extremo distal infradiafragmático.

Impresión:
Examen sin evidencias de tromboembolismo pulmonar. Signos de bronquiolitis y ocupación bronquial derecha por secreciones. Considerar broncoaspiración.. Ateromatosis aórtica y de arterias coronarias.